Informe de TC de tórax

Hallazgos:
Examen técnicamente limitado por imposibilidad de la paciente de mantener apnea en inspiración (gran parte de la adquisición de las imágenes se obtiene en espiración y con artefactos de movimiento). Árbol tráqueo-bronquial principal permeable. Grandes vasos mediastínicos de trayecto y calibre normal. Placas calcificadas en las paredes aorticas. Calcificaciones en el plano de la válvula aórtica. Ambos pulmones presentan zonas de atenuación en vidrio esmerilado (por hipoinsuflación). No se observa imágenes sugerentes de fibrosis pulmonar. Pequeños nódulos calcificados de aspecto benigno en el lobulo superior derecho. Nódulo de 4,6 mm de diámetro en el segmento apical del lobulo superior izquierdo. No se observa derrame pleural. No se observa linfonodos mediastínicos aumentados de tamaño. Corazón de tamaño normal. Calcificaciones en arterias coronarias. Discreto acuñamiento del cuerpo de la séptima vértebra dorsal por aplastamiento de su plataforma superior y muro anterior.

Impresión diagnóstica:
Ateromatosis calcica aortica y coronaria. Pequeño nódulo pulmonar de naturaleza indeterminada en el LSI.